TC de tórax

Descripción de hallazgos:
Vía aérea principal permeable. Tubo traqueal a 25 mm de la carina. Ha aumentado el derrame pleural izquierdo, que es de cuantía moderada. Catéter múltipropósito en la región posterobasal del espacio pleural derecho. El derrame pleural derecho sigue siendo leve y presenta un pequeño lóculo en el segmento superior del lóbulo inferior, que no ha variado. Condensación y atelectasia de los lóbulos inferiores y del lóbulo medio, presentes en examen previo, los focos de la derecha son de leve mayor tamaño. Opacidad alveolar nodular periférica del segmento anterior del lóbulo superior izquierdo, sin cambios. Ha aparecido engrosamiento septal bilateral. Enfisema centrolobulillar y paraseptal bilateral. No se observa neumotórax. Cambios quirúrgicos de prótesis de raíz aórtica - aorta ascendente. Flap de disección desde aorta ascendente distal, con compromiso de origen de la arteria subclavia izquierda, ya descrito. Aneurisma sacular del arco aórtico, también conocido. Corazón globalmente aumentado de tamaño. No se observa derrame pericárdico. Secuela isquémica en la región apical del VI. Linfonodos mediastínicos e hiliares aumentadas de tamaño, sin cambios. Catéter yugular derecho con extremo distal en vena cava superior. Sonda enteral avanzada a abdomen. Esqueleto torácico sin lesiones traumáticas infiltrativas. Alambres de esternotomía bien alineados.

Impresión:
Focos de condensación y atelectasia bilaterales. Derrame pleural bilateral leve a derecha y moderado izquierda, este último de leve mayor cuantía. Signos de edema intersticial. Resto sin cambios significativos.